Tomografía computada de tórax
Descripción de hallazgos: Vía aérea principal permeable. Han aparecido focos de condensación y en vidrio esmerilado peribroncovasculares en los lóbulos inferiores, con respeto subpleural. Leve a moderado enfisema pulmonar centrolobulillar. Se ha resuelto el mínimo derrame pleural descrito previamente. Grandes vasos mediastínicos de calibre conservado. Calcificaciones en el plano valvular aórtico y en la pared de la aorta descendente. Corazón de tamaño normal. No se observa derrame pericárdico. Algunas calcificaciones en el trayecto de las arterias coronarias. No se identifica adenopatías. No se observa lesiones óseas infiltrativas.
Impresión: Focos de condensación de lóbulos inferiores, que pueden ser de origen inflamatorio - infeccioso. En el diagnóstico diferencial, considerar neumonía organizada. Moderado enfisema pulmonar. Ateromatosis aortocoronaria.